INFORME DE TC DE TÓRAX
HALLAZGOS: Examen técnicamente adecuado, con buena opacificación de la arteria pulmonar y sus ramas. No se observan defectos de llene en el árbol arterial pulmonar compatibles con trombos. Tronco de la arteria pulmonar de 26 mm de diámetro. Cámaras cardiacas de tamaño conservado, con relación VD/VI < 1. Grandes vasos mediastínicos sin alteraciones. No se observan linfonodos mediastínicos aumentados de tamaño. Superficies pleurales y pericardio sin alteraciones. Árbol traqueo-bronquial principal permeable. No se identifican focos de de condensación ni nódulos de carácter sospechoso. Banda atelectásicas subsegmentarias en ambos lóbulos inferiores, mayor derecha, lóbulo medio y língula. Esqueleto torácico sin lesiones traumáticas ni infiltrativas evidentes. dispositivo marcapasos sobre músculo pectoral mayor izquierdo, y catéteres con extremo distal en el seno venoso y en la aurícula derecha. Colección hidroaérea parcialmente visible cervical baja derecha asociado a cambios inflamatorios circundantes.
IMPRESIÓN: Examen sin evidencias de tromboembolismo pulmonar. Colección hidroárea cervical baja derecha parcialmente visible.